HALLAZGOS:
Árbol traqueo-bronquial principal permeable. Pulmones sin imágenes de condensación. Leve enfisema paraseptal y centrolobulillar de predominio en lóbulos superiores, sin cambios. Patrón reticular periférico, asociado a algunas bronquiectasias por tracción vidrio esmerilado y panalización, de leve predominio hacia los lóbulos inferiores, estables. No se observa nódulos pulmonares sospechosos. No se observa derrame pleural. Corazón de tamaño normal. El tronco arterial pulmonar mide 31 mm. Ateromatosis cálcica de arterias coronarias y aorta. Esqueleto torácico sin lesiones traumáticas ni destructivas. Nódulos hipodensos tiroideos bilaterales, el mayor a izquierda de 14 mm. Nódulo hipodenso hepático derecho de aspecto quístico de 24 mm, estable.

IMPRESIÓN:
Enfermedad intersticial difusa con fibrosis asociada enfisema pulmonar, sin cambios respecto a estudio previo. Discreta dilatación del tronco arterial pulmonar. Ateromatosis aortocoronaria. Nódulos tiroideos.